Informe de TC de tórax

Descripción de hallazgos:
Árbol tráqueo-bronquial principal permeable. Grandes vasos mediastínicos de trayecto y calibre normal. Banda cicatricial subsegmentaria en el aspecto anteromedial del segmento apicoposterior del LSI. El resto de los nódulos descritos en el examen previo persiste sin variaciones, identificándose, los 5 nódulos restantes, el de mayor tamaño actualmente se ubica en el segmento basal lateral del LID, mide 10 mm de diámetro mayor. Grandes vasos de trayecto y calibre conservado. Corazón de tamaño normal. Pericardio sin alteraciones. Linfonodos hiliares y mediastínicos normales. No se observa derrame pleural. Corazón de tamaño normal. En los arcos costales 7° y 8° a derecha, se observan signos de fracturas antiguas consolidadas, la mas caudal presenta un centro hipodenso.

Impresión:
Resección del nódulo del segmento apicoposterior, sin signos de recidiva local. Nódulos pulmonares bilaterales de naturaleza indeterminada, sin cambios respecto a examen previo. Fracturas costales con signos de consolidación.